TC de tórax
Descripción de hallazgos: Examen limitado por artefacto de movimiento y adquisición en espiración. Árbol tráqueo-bronquial principal permeable, con engrosamiento difuso de las paredes bronquiales. Oclusión completa del bronquio del lóbulo inferior izquierdo con material hipodenso que podría corresponder a secreciones. Atelectasia subtotal del lóbulo inferior izquierdo, donde además es visible un espacio aéreo que parece corresponder a una burbuja de gas de 12 x 9 mm en ubicación pleural - subpulmonar. Leve derrame pleural bilateral. Pericardio sin alteraciones. Corazón de tamaño normal. Calcificaciones en vasos coronarios. Se identifican defectos de llene en ramas segmentarias y subsegmentarias de la arteria pulmonar del campo pulmonar derecho, que comprometen los segmentos lateral y medial del lóbulo medio y el segmento basal posterior del LID, presentes en estudio previo. Trombo de aspecto reciente que comienza en la arteria lobar inferior derecha y compromete los segmentos basal lateral y basal anterior del lóbulo inferior derecho. Tronco de la arteria pulmonar dilatada, mide 37 mm. Aorta torácica de calibre y trayecto conservados con ateromatosis calcificada y placas hipodensas, de superficie irregular, más evidentes en aorta descendente, con pequeña placa ulcerada sin cambios. No se observa linfonodos mediastínicos aumentados de tamaño. Pequeña hernia hiatal por deslizamiento. No se observan lesiones óseas infiltrativas ni destructivas Aumento de tamaño del lóbulo tiroideo izquierdo a expensas de un gran nódulo tabicado hipodenso de 27 mm. Sonda enteral avanzada en abdomen. Catéter yugular derecho y catéter central izquierdo con extremos distales en vena cava superior.
Impresión: Tromboembolismo pulmonar, con nueva imagen en segmentos basal lateral y basal anterior del lóbulo inferior derecho. Atelectasia del lóbulo inferior izquierdo, con oclusión del bronquio lobar, pequeña burbuja en espacio pleural subpulmonar a izquierda. Leve derrame pleural bilateral.